TC de tórax

Descripción de hallazgos:
Árbol traqueo-bronquial permeable. Parénquima pulmonar sin imágenes de condensación ni nódulos. Grandes vasos mediastínicos de trayecto y calibre normal. No se observan linfonodos mediastínicos aumentados de tamaño. Corazón de tamaño normal. Superficies pleurales y pericárdicas sin alteraciones. No se observa derrame pleural ni neumotórax. Esqueleto torácico sin alteraciones. Glándula tiroides aumentada de volumen.

Impresión diagnóstica:
Bocio como hallazgo incidental.